TOMOGRAFÍA COMPUTADA DE TÓRAX
HALLAZGOS: Tráquea y bronquios principales permeables. No se observan nódulos pulmonares. Estructuras vasculares mediastínicas de trayecto y calibre normales. No se observa linfonodos mediastínicos aumentados de tamaño. Nódulo tiroideo izquierdo sin cambios. Corazón de tamaño normal. Pericardio fino.
IMPRESIÓN: Control CA de páncreas, sin evidencia de diseminación intratorácica.